Tomografía computada de tórax

Descripción de hallazgos:
Hay una disminución del tamaño de los linfonodos axilares descritos en el examen anterior, siendo el de diámetro mayor de hasta 11 mm. Los linfonodos cervicales descritos en el examen anterior se observan disminuidos de tamaño. Árbol tráqueo-bronquial principal permeable. En la región superior adyacente a la traquea se observa un traqueocele de 1.3 x 0.9 cm. Pulmones bien insuflados, sin imágenes de condensación. El nódulo pulmonar descrito en el segmento ápico posterior del LSI ha disminuido de tamaño a 4 mm. y es lineal. Grandes vasos mediastínicos de trayecto y calibre normal. No se observa derrame pleural. No se observa linfonodos mediastínicos aumentados de tamaño. Corazón de tamaño normal. Vesícula biliar distendida, y con cálculos en su interior, de hasta 12 mm. Bazo accesorio.

Impresión diagnóstica:
Nódulo pulmonar de LSI, de menor tamaño a estudio previo. Adenopatías axilares bilaterales y en la base del cuello, de menor tamaño que en examen anterior. Traqueocele derecho. Colelitiasis.